Hallazgos: Tubo endotraqueal en bronquio derecho. Árbol traqueo-bronquial principal permeable. Engrosamiento de la pared bronquial, de predominio perihiliar. Focos de condensación y atelectasia basal izquierdo y otros focos más pequeños periféricos que comprometen lóbulo superior derecho y língula. Atelectasia parcial del lóbulo inferior derecho. Áreas de atenuación en vidrio esmerilado, parcheado, bilaterales en lóbulos superiores. Pequeños quistes pulmonares bilaterales de hasta 4 mm. Derrame pleural bilateral moderado mayor a izquierda, con componente intercisural. Corazón de tamaño normal. No se observa derrame pericárdico significativo. Ateromatosis coronaria. Grandes vasos mediastínicos de trayecto y calibre normales. Ateromatosis aórtica y de vasos supra-aórticos. Algunas adenopatías mediastínicas de hasta 11 mm, esta última para traqueal derecha, que pueden ser reactivas. Adenopatías axilares derechas de hasta 27 mm, asociadas a leve aumento de densidad del tejido adiposo circundante. Esqueleto torácico sin evidencia de lesiones destructivas, con cambios degenerativos multisegmentarios. Secuelas de fracturas costales izquierdas. Cambios quirúrgicos en la mama izquierda. Adenopatía retropectoral izquierda de 11 mm. A nivel Reservorio de quimioterapia pectoral derecho, con extremo de catéter en vena braquiocefálica derecha. Leve cantidad de líquido libre peritoneal perihepático y gotiera parietocólica izquierda.
Impresión: Intubación monobronquial derecha. Foco de condensación y atelectasia del lóbulo inferior izquierdo, que puede corresponder a neumonía aspirativa. Pequeños focos de relleno alveolar bilaterales. Derrame pleural bilateral moderado, sin signos de organización. Ateromatosis aórtica, coronaria y de vasos supra-aórticos. Adenopatías axilares derechas y retropectorales izquierdas. Vidrio esmerilado en lóbulos superiores, que puede ser inflamatorio o congestivo.